TC DE TÓRAX
DESCRIPCIÓN DE HALLAZGOS: Densas calcificaciones en el plano valvular aórtico, con un score calcio de 10152,7 UA. Válvula aórtica funcionalmente bicúspide, con fusión de los velos coronarianos. No se observa flap de disección ni hematoma intramural. Las medidas de la raíz aórtica son las siguientes (en mm): plano valvular 26 x 31, región sinusal 37 x 38 x 39, unión sinotubular 33 x 37, aorta ascendente 39 x 39. Aorta ascendente dilatada, mide 49 x 49 mm. No se observa calcificaciones en la aorta ascendente tubular, sólo algunas placas no calcificadas en su porción distal. Placas de ateroma calcificadas pequeñas en el arco aórtico y aorta descendente. Troncos supraaórticos permeables y de calibre normal, no se observa estenosis en arterias subclavias. Tronco de la arteria pulmonar de calibre normal. Corazón de tamaño normal, con aumento de grosor de las paredes del VI. No se observa derrame pericárdico. El origen de las arterias coronarias es normal, dominancia derecha. No se identificaron adenopatías, tampoco derrame pleural. Pequeña hernia diafragmáticas posteriores bilaterales con contenido adiposo. Vía aérea principal permeable. No se observa focos de condensación. Nódulo pulmonar ovalado de 9 mm en el segmento anterior del lóbulo superior derecho (135) y otro nódulo sólido subpleural de 6 mm en segmento basal lateral del lóbulo inferior derecho (224), posiblemente linfonodos intrapulmonares. No se observa nódulos de morfología sospechosa. Focos de vidrio esmerilado parcheados peribroncovasculares en el lóbulo inferior izquierdo. Sin lesiones óseas de carácter destructivo. La distancia mínima entre el pericardio y la tabla interna del esternón es de 4 mm medido a nivel del cuerpo distal. Nódulo hipodenso renal izquierdo de aspecto quístico.
IMPRESIÓN: Signos de valvulopatía aórtica. Válvula aórtica bicúspide. Dilatación de aorta ascendente. Hipertrofia ventricular izquierda. Focos de vidrio esmerilado en lóbulo inferior izquierdo, de aspecto inflamatorio - infeccioso. Pequeño nódulo pulmonar derecho naturaleza indeterminada.